DESCRIPCIÓN DE HALLAZGOS: Árbol traqueo-bronquial principal permeable. Pulmones adecuadamente insuflados, sin imágenes de condensación ni nódulos. Superficies pleurales y pericardio sin alteraciones. Corazón de tamaño normal. Grandes vasos mediastínicos sin alteraciones. Linfonodos mediastínicos de tamaño normal. Esqueleto torácico sin lesiones.
IMPRESIÓN: Examen sin evidencias de diseminación neoplásica intratorácica.